Tomografía computada de tórax
Antecedentes clínicos: Asma. Sospecha de enfermedad pulmonar intersticial difusa.
Hallazgos: Tráquea y bronquios de calibre normal, permeables. Enfisema centrolobulillar y en menor medida paraseptal bilateral de predominio en ambos lóbulos superiores. Discreto engrosamiento intersticial reticular en los segmentos basales de ambos lóbulos inferiores, mayor a derecha, lóbulo medio y língula. No se observa panal ni bronquiectasias por tracción. No se identifican lesiones nodulares pulmonares ni áreas de condensación. No hay evidencias de derrame pleural. Corazón de tamaño normal. Arteria pulmonar de calibre normal. Aorta de calibre y trayecto normal, con placas de ateroma calcificadas en el cayado. Tronco vasculares supraaórticos de calibre normal. No se identifican adenopatías mediastínicas. Pared torácica a sin lesiones. No se identifican lesiones de carácter destructivo. Leves cambios degenerativos de la columna dorsal.
Impresión diagnóstica: Moderado enfisema pulmonar bilateral. Leve reticulado de predominio basal y periférico no específico. Puede estar en contexto de una enfermedad intersticial inicial. Se sugiere controlar. Ateromatosis aórtica.